Informe de TC de tórax
Hallazgos: Árbol traqueo-bronquial principal permeable. Persiste el conglomerado cistoideo con aspecto de dilatación bronquial focal en el segmento anterior del lóbulo superior izquierdo, sin cambios. No se observan focos de condensación ni nódulos sospechosos. Nódulo subpleural en el lóbulo superior izquierdo (imagen 48), nódulos paracisurales bilaterales con aspecto de linfonodos intrapulmonares, sin cambios. Enfisema paraseptal en segmento medial del lóbulo inferior izquierdo, de similar extensión respecto estudio previo. Corazón de tamaño normal. No se observan linfonodos mediastínicos aumentado de tamaño. Esqueleto torácico sin lesiones. Múltiples granulomas esplénicos.
Impresión diagnóstica: Bronquiectasias izquierdas, sin cambios. Nódulos bilaterales con aspecto de linfonodos intrapulmonares, sin cambios. Enfisema paraseptal de similar extensión estudio previo.